Informe de TC de tórax

Hallazgos:
Tubo traqueal ubicado a 35 mm de la carina. Vía aérea principal permeable. Moderado derrame pleural bilateral, mayor a izquierda, con atenuación cercana a 0 UH, sin engrosamientos nodulares pleurales. Atelectasias de gran parte del lóbulo inferior derecho, del segmento ápico-posterior del lóbulo superior izquierdo y del lóbulo inferior izquierdo. Imagen quística de 12 mm en el segmento lateral del lóbulo medio. Corazón de tamaño normal. Leve derrame pericárdico. Cambios post quirúrgicos en aorta ascendente y arco aórtico. Colección líquida mediastínica periaórtica mal delimitada, que se extiende hasta la base de los troncos supraaórticos, con atenuación hasta 26 UH y tenue realce periférico, con presencia de gas en su interior. La colección comprime sin ocluir la vena cava superior. Otra pequeña colección de similares características retroesternal que se extiende el nivel del arco aórtico hasta el tejido adiposo subcutáneo del epigastrio, en relación al trayecto de los drenajes subxifoideos. Dos electrodos epipericárdicos, cuyo trayecto distal pasa a través de la colección de menor tamaño. Persiste flap de disección en aorta descendente. Tronco de la arteria pulmonar de hasta 23 mm. Catéteres venosos centrales yugulares derecho e izquierdo con extremos distales insinuados en vena cava superior. Catéter venoso central subclavio izquierdo con extremo distal en vena innominada. Linfonodos mediastínicos paratraqueales superiores e inferiores derechos de hasta 10 mm. Sonda enteral con extremo distal infradiafragmático. Alambres de esternotomía continuos, bien alineados. No se observa focos de osteolisis esternal.

Impresión:
Colecciones mediastínicas periaórtica y retroesternal con las características descritas. Moderado derrame pleural bilateral, mayor a izquierda. Atelectasia completa del lóbulo inferior izquierdo y de parte del lóbulo inferior derecho. Leve derrame pericárdico.